TC de tórax

Descripción de hallazgos:
Tráquea y bronquios fuente permeables. Masa de partes blandas hiliar derecha, de leve mayor tamaño en relación a tomografía previa, actualmente mide 25 x 12 mm, la cual genera obliteración del lumen del bronquio para el lóbulo medio, con el consiguiente leve aumento en la extensión de las atelectasias del lóbulo medio en relación a tomografía previa. Opacidades centrolobulillares en vidrio esmerilado principalmente en el lóbulo inferior derecho, no presentes en estudio tomográfico previo. Nódulo pulmonar de 3 mm en segmento anterior del lóbulo superior derecho (Imagen 55). Atelectasia subsegmentaria basal derecha. Pleura y pericardio normales. Corazón de tamaño normal. Grandes vasos mediastínicos de calibre y trayecto conservado. Catéter venoso central izquierdo con reservorio ubicado en hemitórax izquierdo, y extremo distal en vena cava superior. Esófago dilatado, sin cambios respecto a tomografía previa. Persisten de similar tamaño adenopatías hiliares derechas y mediastínicas. Persisten las lesiones óseas más destacadas que en estudio previo, particularmente las lesiones de columna dorsal.

Impresión:
Leve aumento de la lesión neoplásica hiliar derecha al comparar con examen anterior. Hallazgos en el lóbulo inferior derecho impresionan corresponder a cambios inflamatorios (bronquiolitis). Adenopatías sin cambios significativos con respecto a estudio previo. Metástasis óseas.